TC de tórax

Antecedentes:
Fibrosis pulmonar. Se compara con examen de 2016.

Descripción de hallazgos:
Vía aérea principal permeable, con algunas secreciones en el lumen de la tráquea. Engrosamiento difuso de las paredes bronquiales. Enfisema paraseptal leve. No se observa focos de condensación ni nódulos pulmonares de morfología sospechosa. Persiste enfermedad pulmonar difusa caracterizada por opacidades reticulares bilaterales periféricas de predominio basal, asociadas a bronquiolectasias y bronquiectasias por tracción, con algunos focos de panalización, de leve mayor cuantía que en examen previo, esto dado por menor volumen de los lóbulos inferiores, mejor definición del foco de panalización en la base derecha y reemplazo de algunas áreas de retículo por bronquiolectasias por tracción. No se observa derrame pleural. Grandes vasos mediastínicos de calibre normal, el tronco arteria pulmonar mide 27 mm. Calcificaciones parietales aórticas de troncos supraaórticos. Corazón de tamaño normal, no se observa derrame pericárdico. Calcificaciones en arterias coronarias. Linfonodos mediastínicos levemente aumentados de tamaño hasta 11 mm. Hernia hiatal por deslizamiento. Nódulos hipodensos renales bilaterales, posiblemente quistes a también sin cambios significativos. Esqueleto torácico sin lesiones destructivas. Secuelas de fracturas costales anteriores derechas.

Impresión:
Enfermedad pulmonar difusa fibrosante, con patrón compatible con UIP, con leve progresión. Enfisema pulmonar. Ateromatosis aortocoronaria. Hernia hiatal. Adenopatías mediastínicas.